Tomografía computada de tórax
Descripción de hallazgos: Artefactos de movimiento basales que limitan parcialmente la evaluación. Cánula de traqueostomia con extremo distal a 60 mm de la carina, en contacto con la pared antero-lateral izquierda del tercio superior de la tráquea. Secreciones en bronquios del lóbulo inferior derecho. Leve enfisema paraseptal y centrolobulillar, sin cambios. Disminución de la densidad y extensión de las opacidades en vidrio esmerilado parcheadas bilaterales de similar distribución. Ha aparecido un foco de condensación en segmento basal posterior del lóbulo inferior derecho de base pleural y escasas opacidades de relleno alveolar basal posterior izquierdo. Dos pequeñas opacidades centrolobulillares en el segmento medial del lóbulo medio. Ha aparecido leve derrame pleural bilateral, con extensión cisural, de contenido liquido, sin loculaciones. Corazón de tamaño normal. Grandes vasos mediastínicos de trayecto y calibre normales. Ateromatosis parcialmente calcificada aortica y de las arterias coronarias. Vía venosa con extremo en aurícula derecha. No se observan linfonodos mediastínicos aumentados de tamaño. Sonda enteral avanzada a abdomen. Nódulo hipodenso ovalado de 10 mm del lóbulo tiroideo derecho, sin cambios, Resto del estudio sin cambios.
Impresión: Disminución de los focos de vidrio esmerilado bilaterales. Aparición de pequeños focos de relleno alveolar basales, el de mayor tamaño a derecha, de posible origen inflamatorio- infeccioso Leve derrame pleural bilateral. Resto del estudio sin cambios.